TC de tórax
Hallazgos: Árbol traqueo-bronquial principal permeable. Engrosamiento de las paredes bronquiales. Leve dilatación bronquial cilíndrica bibasal. No se identifican imágenes de condensación ni nódulos sospechosos. Tampoco signos de enfermedad pulmonar intersticial. Atelectasias subsegmentarias basales posteriores bilaterales. Superficies pleurales y pericardio sin alteraciones. Corazón de tamaño normal. Grandes vasos mediastínicos de trayecto y calibre normales. Ateromatosis aortica calcificada y en los orígenes del tronco arterial braquiocefálico derecho y arteria subclavia izquierda, sin determinar estenosis significativa. No se observan linfonodos mediastínicos aumentados de tamaño. Tiroides aumentada de tamaño, con nódulos bilaterales. Esqueleto torácico sin lesiones.
Impresión: Bronquiolectasias bibasales. Ateromatosis aórtica y de arterias supraaórticas. Bocio nodular.